Descripción de hallazgos:
Traquea y vía aérea principal permeables. Pulmones adecuadamente insuflados. En comparación con examen previo se mantiene el nódulo pulmonar en el segmento basal posterior del lóbulo inferior derecho de 4 mm calcificado. No se identifican focos de condensación. No se identifica derrame pleural ni neumotórax. Grandes vasos mediastínicos de morfología habitual. La aorta ascendente mide 31 mm y la descendente 22 mm. El tronco de la arteria pulmonar mide 29 mm. No se identifican linfonodos aumentados de tamaño mediastínico. Corazón de tamaño normal, sin signos de derrame pericárdico. Nódulo de 8 mm en el lóbulo tiroideo izquierdo.

Impresión:
Nódulo pulmonar derecho de aspecto benigno. Nódulo tiroideo.